Informe de TC de tórax
Hallazgos: Árbol traqueo-bronquial principal permeable. Pulmones adecuadamente insuflados, sin imágenes de condensación. Nódulo de 4 mm en el segmento superior del LID. Leve enfisema paraseptal apical bilateral. Banda atelectasica basal izquierda. Superficies pleurales y pericardio sin alteraciones. Corazón de tamaño normal. Tronco de la arteria pulmonar de 29 mm de diámetro. Relación VD/VI < 1. Ambos valores en rango normal. Defecto de llenado, en arteria pulmonar derecha y segmentos para el el LSD y el LID, en este último asociado a dilatación de su calibre, compatibles con tromboembolismo pulmonar. El resto de los grandes vasos mediastínicos de trayecto y calibre normales. No se observan linfonodos mediastínicos aumentados de tamaño. Esqueleto torácico sin lesiones.
Impresión diagnóstica: Signos de tromboembolismo pulmonar en el tronco de la arteria pulmonar derecha y segmentario para los lóbulos superior e inferior y sin signos de sobrecarga del ventrículo derecho. Nódulo pulmonar derecho, de naturaleza indeterminada.